Hallazgos: Vía aérea principal permeable. No se observa focos de condensación. Múltiples nódulos y opacidades nodulares pulmonares bilaterales, que predominan en los lóbulos superiores, varios de ellos de morfología estrellada y cavitados, todos menores de 10 mm. Enfisema centrolobulillar bilateral. Tenues opacidades en vidrio esmerilado pulmonares bilaterales de distribución en parche, de predominio en lóbulo medio y língula. No se observa derrame pleural. Grandes vasos mediastínicos de calibre conservado, con extensas placas calcificadas aórticas y en troncos supraaórticos, especialmente en el arco aórtico. Corazón de tamaño normal. Calcificaciones en arterias coronarias y plano valvular mitral. Linfonodos mediastínicos de hasta 9 mm.
Impresión: Hallazgos compatibles con histiocitosis de células de Langerhans. Las opacidades pulmonares en vidrio esmerilado bilaterales pudieran corresponder a áreas de neumonia descamativa. Enfisema pulmonar. Ateromatosis cálcica aórtica, de troncos supraaórticos y de arterias coronarias.